Descripción de hallazgos: Árbol traqueo-bronquial principal permeable. Parénquima pulmonar sin imágenes de condensación ni nódulos sospechosos. Superficies pleurales y pericardio sin alteraciones. Corazón de tamaño normal. Algunas calcificaciones en la válvula aórtica. Grandes vasos mediastínicos de trayecto y calibre normal. Como variante anatómica se aprecia origen común de la carótida izquierda y el tronco braquiocefálico. No se observa linfonodos mediastínicos aumentados de tamaño. No se aprecian lesiones óseas traumáticas ni destructivas. Leves cambios degenerativos de columna una calcificación completa del ligamento longitudinal anterior entre T3 y T4. En las partes blandas la pared torácica no se observan procesos expansivos o colecciones.
Impresión: Examen sin hallazgos significativos.